TC de tórax
Descripción de hallazgos: Árbol traqueo-bronquial principal permeable. Engrosamiento peribronquial, más evidente en lóbulo medio y língula, con algunas impactaciones mucosas e imágenes en árbol en brote; además de múltiples nódulos centrolobulillares, algunos con atenuación en vidrio esmerilado y otros más condensantes, que comprometen ambos campos pulmonares, haciéndose más confluentes en el LII y en la língula. No se observan nódulos pulmonares sospechosos. Enfisema pleural bilateral, de predominio paraseptal, bilateral, más evidente en la región apical. No se observa derrame pleural. Corazón de tamaño normal. Mínimo derrame pericardico. Grandes vasos mediastínicos de trayecto y calibre normales. Escasas placas de ateroma en el cayado aórtico. Linfonodos mediastínicos el de mayor tamaño paratraqueal izquierdo de 10 mm en su eje menor, de aspecto reactivo. Esqueleto torácico sin lesiones traumáticas recientes ni lesiones destructivas. Fragmentos óseos corticados en los extremos de los elementos posteriores de T3 y T6 que podrían corresponder a fracturas antiguas.
Impresión diagnóstica: Bronquiolitis respiratoria. Como primera posibilidad, de etiología inflamatoria-infecciosa. Considerar en el diagnóstico diferencial TBC , Enfisema pulmonar paraseptal.